Informe de TC de tórax
Hallazgos: Se obtiene contraste adecuado de la arteria pulmonar. Arteria pulmonar de calibre normal a nivel de su tronco, sin defectos endoluminales. Trombo en la rama derecha parcialmente obstrucitivo extendiendose hacia tronco anterior, rama descendente y algunas ramas segmentarias basales. Corazón de tamaño normal, relación ventrículo derecho, ventrículo izquierdo menor a 1. A nivel del segmento basal anterior y lateral del lobulo inferior derecho se observan opacidades cuneiformes con base pleural sugerentes de focos de infarto o hemorragia. Arbol tráqueo bronquial de calibre normal, permeables. Aorta de calibre conservado. No se identifican linfonodos mediastínicos aumentados de volumen. En los cortes disponibles de abdomen se observa defecto de llene y aumento del calibre de vena femoral común y de iliaca externa.
Impresión: Tromboembolismo pulmonar . No se observa signos sugerentes de sobrecarga ventricular derecha. Trombosis de vena femoral común izquierda y de iliaca ipsi lateral.